Informe de TC de tórax
Hallazgos: Árbol traqueo-bronquial principal permeable. Pequeño divertículo traqueal de 3 mm. Bronquiectasias cilíndricas asociado a atelectasias subsegmentarias del lóbulo inferior derecho. Algunas bronquiectasias focales asociado a engrosamiento de las paredes bronquiales e impactación mucosa y pequeños nódulos centrolobulillares en el lóbulo superior izquierdo. No se observan imágenes de condensación. Se identifican tres nódulos sólidos de ubicación subpleurales, dos de ellos ubicados en el segmento basal anteromedial del lóbulo inferior izquierdo, miden aproximadamente 7 mm, en su eje mayor (imagen 230, 248) y otro nódulo de menor tamaño, ovalado, en el segmento apical del lóbulo superior derecho, mide 4 mm (imagen 149). Múltiples nódulos completamente calcificados de distribución periférica de mayor predominio en el lóbulo superior, benignos. Leve derrame pleural derecho, no tabicado, sin realce de las hojas pleurales. Presenta placa calcificada basal derecha. Pericardio sin alteraciones. No se observa derrame pericardico. Corazón de tamaño normal. Ateromatosis calcificada coronaria. Grandes vasos mediastínicos de calibre conservado. Se identifica malformación vascular en región axilar izquierda, dependiente de la arteria subclavia izquierda, con calcificaciones en su pared. No se observan linfonodos mediastínicos aumentados de tamaño. Linfonodo hiliar derecho calcificado de 10 mm. Esqueleto torácico sin lesiones traumáticas ni infiltrativas evidentes.
Impresión: Leve derrame pleural derecho. Placa calcificada basal derecha. Signos de bronquiolitis infecciosa en el lóbulo superior izquierdo. Bronquiectasias cilíndricas asociado a atelectasias subsegmentarias del lóbulo inferior derecho. Nódulos pulmonares bilaterales de naturaleza indeterminada. Ateromatosis aorto-coronaria.